INFORME DE TC DE TÓRAX
HALLAZGOS: Artefacto de movimiento cardiaco, que degrada la calidad de la imagen. Adecuado contraste de arteria pulmonar y ramas principales. No se observa defectos de llene sugerentes de trombos. Tronco de la arteria pulmonar de calibre normal. Corazón de tamaño conservado, con una relación VD - VI menor a 1. No se observa trombosis intracavitarios. Aorta torácica de calibre conservado. Algunos linfonodos cervicales inferiores y mediastínicos menores de 10 mm. Vía aérea principal permeable. Foco de condensación que compromete el segmento medial del lóbulo medio. Fenómenos atelectásicos bibasales. No se observan nódulos pulmonares sospechosos. No se observa derrame pleural.
IMPRESIÓN: Examen sin evidencias de tromboembolía pulmonar. Foco de condensación en lóbulo medio.